Descripción de hallazgos:
Árbol traqueo-bronquial principal permeable. Leve engrosamiento bronquial. Nódulos pulmonares bilaterales de distribución perilinfática, de predominio en lóbulos superiores, algunos confluentes, especialmente en el lóbulo superior derecho, conocidos en exámenes desde el 2012, no han aparecido nuevos nódulos. Moderado enfisema paraseptal y centrolobulillar, con formación de bulas hasta 57 mm. No se identifica derrame pleural ni pericárdico. Corazón de tamaño normal. Grandes vasos mediastínicos de trayecto y calibre normal. Placas de ateroma hipodensas parietales aórticas. Algunas adenopatías subaórticas, paratraqueales inferior bilaterales, subcarinales, paracardíacas derechas, retrocrurales derechas e hiliares bilaterales, algunas de ellas calcificadas, sin cambios respecto a estudio previo. Leve disminución de altura de cuerpos vertebrales dorsales medios. No se observa lesiones óseas infiltrativas. Secuelas de fracturas costales derechas. Tornillo en la cabeza humeral izquierda.

Impresión:
Nódulos pulmonares bilaterales de distribución perilinfática, en contexto de silicosis, sin cambios significativos. Adenopatías hiliares y mediastínicas, también sin cambios. Moderado enfisema pulmonar. Ateromatosis aórtica.